Hallazgos:
Se logra adecuado contraste a nivel de arteria pulmonar y ramas segmentarias. No se observan defectos de llene sugerentes de trombos. Arteria pulmonar a nivel de la bifurcación de calibre normal. Cámaras cardiacas de tamaño normal, sin desviación de septo y con relación VD/VI menor a 1. Contenido con densidad de partes blandas en bronquio para el segmento medial del lóbulo medio, resto del árbol tráqueo-bronquial principal permeable. Condensación en el lóbulo medio, principalmente segmento medial. Otros focos de relleno alveolar más pequeños en segmento basal medial del LID y segmento basal lateral de LII. Pequeños nódulos, algunos con morfología en árbol en brote en segmento basal anterior de LID. Enfisema centrololubillar de predominio en lóbulos superiores. No se observa derrame pleural. Adenopatías mediastínicas la mayor ubicación subcarinal de 13 mm.

Impresión diagnóstica:
Examen negativo para tromboembolismo pulmonar. Hallazgos compatibles con neumonia multifocal. Adenopatías mediastínicas. Enfisema centrololubillar leve.